TC de tórax

Hallazgos:
Artefacto por movimiento respiratorio. Árbol traqueo-bronquial principal permeable. Focos de relleno alveolar en los segmentos basal posterior y superior del lóbulo inferior izquierdo aspecto inflamatorio-infeccioso. Hay algunos otros pequeños focos de relleno alveolar en lóbulo inferior y superior del LID, de menor magnitud. Persiste tenue vidrio esmerilado bilateral parcheado. Superficie pleural y pericardio sin alteraciones. Corazón de tamaño normal. Calcificaciones de arterias coronarias. Grandes vasos mediastínicos de trayecto y calibre normales. Placas de ateroma cálcicas en la aorta torácica. No se observa linfonodos mediastínicos mayores a 10 mm. Esqueleto torácico sin lesiones traumáticas ni infiltrativas evidentes. Nódulos tiroideos bilaterales, con un nódulo mixto dominante a derecha de aproximadamente 37 mm, en cambios significativos.

Impresión:
Focos de condensación bibasales, mayor a izquierda. Ateromatosis cálcica arterias coronarias y de la aorta torácica.